TOMOGRAFÍA COMPUTADA DE TÓRAX

HALLAZGOS:
Arbol tráqueo bronquial principal permeable. No hay foco de condensación. Nódulo para-cisural calcificado de 6 mm. en segmento anterior de lóbulo superior derecho. Superficies pleurales y pericárdicas sin alteraciones. No se observa derrame pleural. Grandes vasos mediastínicos son de trayecto y calibre conservado. La aorta ascendente mide 31 mm., aorta descendente 20 y el tronco de la arteria pulmonar 23 mm. Ateromatosis aórtica calcificada y de arteria coronaria. Disminución de calibre de la aorta descendente con un lúmen distal no mayor de 12 mm, luego presenta leve dilatación y en región abdominal recupera su calibre normal. Linfonodos mediastínicos menores a 10 mm., presenta algunos linfonodos calcificados mediastínicos. Parénquima tiroídeo normal. Esqueleto óseo sin lesiones destructivas. Pequeña hernia hiatal por deslizamiento.

IMPRESIÓN:
Sin hallazgos sugerentes de una TBC activa. Nódulo pulmonar calcificado de aspecto benigno lóbulo superior derecho. Ateromatosis aórtica y de vasos coronarios. Pequeña hernia hiatal.